TC de tórax

Descripción de hallazgos:
Árbol traqueo-bronquial principal permeable. Condensación - atelectasia completa del lóbulo inferior derecho y parcial del lóbulo medio. Opacidades mal definidas en vidrio esmerilado a nivel de los lóbulos medio e inferior izquierdo asociado a la presencia de numeroso focos de relleno alveolar de distribución peribronvasculares algo mas confluentes a derecha. Extenso derrame pleural subpulmonar pleural derecho. Derrame pericardio laminar. Corazón de tamaño normal. Grandes vasos mediastínicos de trayecto y calibre normales. Ateromatosis cálcica de aorta y troncos supra-aorticos. No se observan linfonodos mediastínicos aumentados de tamaño. Esqueleto torácico sin lesiones. Signos de daño hepático crónico y quiste hepático de 10 mm sin cambios respecto a estudio del 27/12/14. Moderada cantidad de liquido peritoneal a nivel perihepático. Glándula tiroides difusamente aumentada de tamaño, que alcanza un diámetro anteroposterior de 3 cm.

Impresión diagnóstica:
Condensación - atelectasia del lóbulo inferior derecho y en menor medida del lóbulo medio, con focos de relleno alveolar y vidrio esmerilado bilaterales, mayor a derecha, posiblemente de origen inflamatorio-infeccioso. Extenso derrame pleural derecho subpulmonar ¿loculado?. Derrame pericardico laminar. Ateromatosis cálcica de aorta y troncos supra-aorticos. Signos de daño hepático crónico con moderada cantidad de líquido peritoneal a nivel peri-hepático. Bocio. Se sugiere complementar estudio con ecografía.